Tomografía computada de tórax
Descripción de hallazgos: Examen técnicamente adecuado, con buena opacificación de la arteria pulmonar y sus ramas. No se observan defectos de llene en el árbol arterial pulmonar compatibles con trombos. Tronco de la arteria pulmonar de 25 mm de diámetro. Cámaras cardiacas de tamaño aumentado, con relación VD/VI mayor a 1. Leve derrame pericárdico. Grandes vasos mediastínicos sin alteraciones. Ateromatosis calcificada de arterias coronarias. Placas calcificadas en la revisión aórtica y aorta descendente. Linfonodos mediastínicos prevasculares, paratraqueales inferiores y subcarinales de hasta 11 mm. Linfonodos periesofágicos de hasta 8 mm. Superficies pleurales y pericardio sin alteraciones. Árbol traqueo-bronquial principal permeable. Pulmones sin imágenes de condensación ni nódulos sospechosos. Engrosamiento septal hacia los lóbulos inferiores Esqueleto torácico sin lesiones traumáticas ni infiltrativas evidentes. Marcapasos tercio superior del hemitórax derecho, con cables de electrodos continuos, con extremos distales en VD. Electrodos abandonados en ambos hemitorax.
Impresión: Examen sin evidencias de tromboembolismo pulmonar. Signos de edema pulmonar intersticial. Cardiomegalia. Leve derrame pericárdico. Ateromatosis aortocoronaria.